Descripción de hallazgos: En el lóbulo superior derecho el nódulo visualizado en exámenes previos no presenta cambios de su morfología ni tamaño, no mide más de 3 mm. No han aparecido otros nódulos. No se observan focos de condensación ni signos de enfermedad intersticial. Grandes vasos de configuración y calibre normal. Corazón de tamaño conservado. No se observan linfonodos hiliares o mediastínicos aumentados de tamaño. Esteatosis hepática difusa.
Impresión: Pequeño nódulo en el lóbulo superior derecho, sin cambios al comparar con estudios previos. Dado que no presenta variaciones desde Enero del año 2008, corresponde a un nódulo benigno.